TOMOGRAFÍA COMPUTADA DE TÓRAX

DESCRIPCIÓN DE HALLAZGOS:
Vía aérea principal permeable. Parénquima pulmonar sin imágenes de condensación ni nódulos. Bulas en el vértice del segmento apicoposterior del lóbulo superior izquierdo la mayor de 18 mm y en el segmento superior del lóbulo inferior izquierdo de 9 mm. Mínima cantidad de neumotórax laminar apical izquierdo. Corazón de tamaño normal. Pericardio sin alteraciones. No se observa linfonodos mediastínicos aumentados de tamaño. Tubo de pleurostomía ingresando por el tercio medio del hemitórax izquierdo con extremo distal adyacente a la pleura. Leve cantidad de enfisema de partes blandas en pared torácica izquierda. Nódulo tiroideo izquierdo de 1 cm. Lesión hipodensa renal izquierda de 20 mm. Esqueleto torácico sin alteraciones.

IMPRESIÓN:
Neumotórax laminar residual apical izquierdo. Bulas apicales izquierdas. Nódulo tiroídeo izquierdo. Lesión hipodensa renal izquierda